Informe de TC de tórax

Descripción de hallazgos:
Vía aérea principal permeable. No se observa focos de condensación ni nódulos pulmonares. Superficie pleural lisa, no se observa derrame. Grandes vasos mediastínicos permeables y de calibre normal. Corazón de tamaño normal, no se observa derrame pericárdico. No se observaron adenopatías. Sin lesiones óseas de carácter agresivo.

Impresión:
Sin evidencia de diseminación torácica.